Tomografía computada de tórax

Hallazgos:
Árbol traqueo-bronquial principal permeable. Atelectasia subsegmentaria basal posterior derecha. No se identifican imágenes de condensación ni nódulos. Superficies pleurales y pericardio sin alteraciones. Corazón de tamaño normal. Grandes vasos mediastínicos de trayecto y calibre normales. No se observan linfonodos mediastínicos aumentados de tamaño. Tiroides de aspecto normal. En el octavo arco anterior costal derecho se identifica una lesión redondeada de bordes escleróticos bien definidos, de aspecto no agresivo. Espondilosis dorsal. Reservorio de quimioterapia en región pectoral derecha, con su extremo disal en vena cava superior.

Impresión:
Examen sin hallazgos sugerentes de diseminación de su enfermedad en el tórax.